INFORME DE TC DE TÓRAX

HALLAZGOS:
Árbol traqueo bronquial principal permeable, de calibre normal. Pulmones adecuadamente insuflados, sin imágenes de condensación ni nódulos sospechosos. Tenues bandas atelectásicas basales derechas. Pericardio sin alteraciones. Corazón de tamaño normal. Grandes vasos mediastínicos de trayecto y calibre conservado. No se observan linfonodos mediastínicos mayores de 10 mm. Esqueleto torácico sin lesiones traumáticas ni destructivas evidentes. Hemanngioma en cuerpo vertebral de T10.

IMPRESIÓN DIAGNÓSTICA:
Examen sin evidencias de diseminación intratorácica secundaria.